Informe de TC de tórax
Hallazgos: Árbol traqueo-bronquial principal permeable. No se identifican imágenes de condensación. Pequeño nódulo pulmonar de 4 mm adosado a una estructura vascular en el segmento anterior del lóbulo superior derecho, que pudiera corresponder a un linfonodo intrapulmonar. (Imagen 141). No se identifican otros nódulos mayores de 3 mm. Grandes vasos mediastínicos de calibre y trayecto conservados. Pericardio y superficie pleural sin alteraciones. Corazón de tamaño normal. No se identifican linfonodos mediastínicos ni axilares aumentado de tamaño. Esqueleto torácico sin lesiones de aspecto infiltrativo ni destructivas evidentes.
Impresión: Pequeño nódulo pulmonar derecho, que puede corresponder a un linfonodo intrapulmonar, pero dado los antecedentes se sugiere seguimiento.